Informe de TC de tórax
Hallazgos: Examen técnicamente adecuado, con buena opacificación de la arteria pulmonar y sus ramas. No se observan defectos de llene en el árbol arterial pulmonar compatibles con trombos. Tronco de la arteria pulmonar de 24 mm de diámetro. Cámaras cardiacas de tamaño conservado, con relación VD/VI < 1. Grandes vasos mediastínicos sin alteraciones. Aorta elongada. Ateromatosis cálcica aorto-coronaria. No se observan linfonodos mediastínicos aumentados de tamaño. Superficies pleurales y pericardio sin alteraciones. Árbol traqueo-bronquial principal permeable. Engrosamiento bronquial bilateral con secreciones en dos bronquiales en los lóbulos inferiores. Atelectasias bibasales subsegmentarias de mayor magnitud a izquierda. Moderado enfisema pulmonar de predominio centrolobulillar con algunas bulas subpleurales en el ápice derecho de hasta 22 x 12 mm. Opacidades parcheadas en vidrio esmerilado peribronquiales en la lingula. No se identifican imágenes de condensación ni nódulos. Esqueleto torácico sin lesiones.
Impresión: Examen sin evidencias de tromboembolismo pulmonar. Enfisema pulmonar moderado. Signos inflamatorios bronquiales. Opacidades parcheadas en vidrio esmerilado lingulares posiblemente en contexto de cuadro inflamatorio-infeccioso Ateromatosis aorto-coronaria.